HALLAZGOS: Árbol tráqueo-bronquial principal permeable. Parénquima pulmonar sin imágenes de condensación ni nódulos de aspecto sospechoso. Banda atelectásica basal izquierda. Corazón de tamaño normal. No se observa derrame pericárdico. Grandes vasos mediastínicos de trayecto y calibre normales. No se observa linfonodos mediastínicos aumentados de tamaño. No se observa derrame pleural. Esqueleto torácico sin evidencias de lesiones destructivas.
IMPRESIÓN DIAGNÓSTICA: Examen sin evidencias de diseminación intratorácica de primario conocido.